Tomografía computada de tórax
Hallazgos: Árbol tráqueo-bronquial principal permeable. Grandes vasos mediastínicos de trayecto y calibre normal. Pulmones bien insuflados, sin sombras de condensación. Densidades centrolobulillares, algunos en vidrio esmerilados, en los segmentos apicoposterior y posterior de ambos lobulos superiores, algunos con morfología en arbol en brote. Pequeña atelectasia pasiva en el segmento basal posterior del lóbulo inferior derecho. Leve derrame pleural bilateral, mayor a derecha. No se observa linfonodos mediastínicos aumentados de tamaño, salvo uno subcarinal de 16 mm con centro hipodenso. Pequeñas adenopatías hiliares, una de ellas tambien con centro hipodenso Corazón de tamaño normal.
Impresión diagnóstica: Nodulos centrolobulillares, asociado a imágenes en árbol en brote y adenopatias hiliares, sugerentes de un proceso infeccioso ¿TBC? Leve derrame pleural bilateral.